Tomografía computada de tórax

Hallazgos:
Árbol tráqueo-bronquial principal permeable. Pulmones algo hipoinsuflados. No se observan imágenes sugerentes de condensación. En el segmento anterior y posterior del lóbulo superior derecho, se observan pequeñas imágenes nodulares centrolobulillares y árbol en brote. Escasas imágenes similares en la base derecha. Tenue patrón en mosaico que sugiere cambios obstructivos de la vía aérea. Banda atelectásica del lóbulo medio. No se observan nódulos sospechosos. Nódulo calcificado de 3,7 mm en el segmento apical del lóbulo superior derecho. No se observa derrame pleural ni neumotórax. Grandes vasos de trayecto conservado. Arco aórtico mide hasta 36 mm. Aorta descendente mide 28 mm y tronco de la arteria pulmonar mide 31 mm. Se observan pequeñas calcificaciones en arterias coronarias y en válvula aórtica. Corazón aumentado de tamaño. Pericardio sin alteraciones. No se observan adenopatías mediastínicas. Pequeño linfonodo paratraqueal superior derecho que mide 10 mm. Extensa calcificación aórtica. Múltiples imágenes hipodensas óseas que pueden estar en contexto de osteopenia difusa. No se observan lesiones óseas traumáticas ni destructivas. Cambios degenerativos en la columna dorsal importantes caracterizados por osteofitos. Disminución de espacio articular y esclerosis subcondral.

Impresión:
Signos de compromiso inflamatorio-infeccioso de la vía aérea pequeña en el segmento anterior y posterior del lóbulo superior derecho. Hallazgos sugerentes de obstrucción de la vía aérea distal. Cardiomegalia.